TC de tórax

Descripción de hallazgos:
Árbol traqueo bronquial principal permeable. Impactaciones mucosas en la vía aérea distal del lóbulo medio y língula. Se han resuelto los focos de condensación descritos en estudio previo, en su lugar se observa sólo pequeños focos de opacidad en vidrio esmerilado en lóbulo medio, língula y segmentos basales bilaterales de lóbulos inferiores y escasos nodulillos centrolobulillares periféricos en lóbulo medio y língula. No se observan nódulos pulmonares de aspecto sospechoso. No se evidencia derrame pleural. Corazón de tamaño normal. Grandes vasos mediastínicos son de trayecto y calibre normal. Linfonodos hiliares y mediastínicos de tamaño normal. No se observa lesiones traumáticas ni infiltrativas en columna dorsal. Pequeña calcificación mamaria derecha.

Impresión:
Resolución casi completa de los focos de condensación descritos en examen previo.